Informe de TC de tórax
Hallazgos: Tráquea y bronquios permeables. Secreciones en bronquios fuentes, mayores a izquierda. No se han agregado lesiones nodulares pulmonares sospechosas ni áreas de condensación. Persistencia de las opacidades lineales basales bilaterales asociado a calcificaciones dendriformes, que no han variado significativamente. No se observa panalización. Superficies pleurales sin engrosamientos o derrame. Leve ateromatosis aórtica. Aorta en su porción sinusal mide 38 mm. Aorta ascendente mide hasta 38 mm. Restantes grandes vasos mediastínicos de calibre conservado. Pericardio sin alteraciones. No se observa derrame pleural. Corazón de tamaño conservado. Calcificaciones en vasos coronarios izquierdos. No se observan adenopatías mediastínicas ni axilares. Cambios postquirúrgicos de gastrectomía subtotal, con ascenso la unión esofagogástrica con caracteres de hernia hiatal por deslizamiento. Esqueleto torácico sin lesiones de aspecto infiltrativas ni destructivas evidentes.
Impresión diagnóstica: Control Ca gástrico operado sin evidencias de diseminación al tórax. Cambios postquirúrgicos de gastrectomía subtotal, con pequeña hernia hiatal. Calcificaciones distróficas, sin variación respecto del control previo. Ateromatosis aortocoronaria.